TC de tórax

Descripción de hallazgos:
Tráquea y bronquios permeables. Parénquima pulmonar de estructura normal, sin focos de condensación ni nódulos sospechosos. No se observa derrame pleural. Corazón y grandes vasos sin cambios. No se observan adenopatías hiliares o mediastínicas. Linfonodos cervicales y axilares normales. No se observan lesiones óseas.

Impresión:
Examen sin hallazgos sugerentes de diseminación secundaria en el tórax.